Descripción de hallazgos: Examen técnicamente adecuado, con buena opacificación de la arteria pulmonar y sus ramas. No se observan defectos de llene en el árbol arterial pulmonar compatibles con trombos. Tronco de la arteria pulmonar de 23 mm de diámetro. Cámaras cardiacas de tamaño conservado, con relación VD/VI < 1. Grandes vasos mediastínicos de disposición normal.. No se observan linfonodos mediastínicos aumentados de tamaño. Neumomediastino, posiblemente postquirúrgico. Derrame pleural bilateral, leve a derecha y moderado a izquierda No se observa derrame pericárdico Árbol traqueo-bronquial principal permeable. Atelectasias pasivas bibasales parciales. Atelectasia subsegmentaria lingular. No se observan imágenes de condensación ni nódulos sospechosos. Múltiples nódulos tiroideos, el mayor de ellos de 17 mm a izquierda.
Impresión: Examen sin evidencias de tromboembolismo pulmonar actual. Derrame pleural bilateral, leve a derecha y moderado a izquierda, con atelectasias pasivas secundarias. Neumomediastino. Nódulos tiroideos.